TC de tórax

Hallazgos:
Examen técnicamente adecuado, con buena opacificación de la arteria pulmonar y sus ramas. Defecto de llene de la rama de la arteria pulmonar para el segmento basal medial y basal posterior derecho compatible con trombo. Tronco de la arteria pulmonar de 27 mm de diámetro. Cámaras cardiacas con relación VD/VI < 1. Grandes vasos mediastínicos sin alteraciones. No se observan linfonodos mediastínicos aumentados de tamaño. Superficies pleurales y pericardio sin alteraciones significativas. Mínima cantidad de líquido intercisural a derecha. Árbol traqueo-bronquial principal permeable. Pulmones sin imágenes de condensación ni nódulos. Enfisema paraseptal y bullas apicales derechas. Atelectasias subsegmentarias bilaterales. Opacidades en vidrio esmerilado de predominio en el LID, con disminución de volumen del mismo lóbulo. Engrosamiento del intersticio periférico de predominio bibasal, asociado a bronquiectasias del lóbulo inferior derecho. Dilatación esofágica con contenido de densidad líquida. Esqueleto torácico sin lesiones traumáticas ni infiltrativas evidentes.

Impresión diagnóstica:
Hallazgos compatibles con tromboembolismo pulmonar de la rama de la arteria pulmonar para el segmento basal medial y basal posterior derecho, sin signos de sobrecarga del VD ni de hipertensión pulmonar. Enfisema paraseptal y bullas apicales. Los hallazgos parenquimatosos pulmonares descritos pueden estar en contexto de enfermedad pulmonar difusa con elementos fibróticos. Dilatación esofágica, concordante con antecedente de esclerodermia.